TC de tórax
Descripción de hallazgos: Árbol traqueo-bronquial principal permeable. Pulmones adecuadamente insuflados. Nódulos pulmonares paracisural de 3 mm en el lóbulo medio y subpleural calcificado de 3 mm en el segmento basal lateral del LID, sin cambios respecto a exámenes previos. Superficies pleurales y pericardio sin alteraciones. Corazón de tamaño normal. Grandes vasos mediastínicos de trayecto y calibre normales. Leve ateromatosis cálcica aórtica. Reservorio de quimioterapia en región pectoral derecha, con catéter subclavio derecho con su extremo en vena cava superior. Linfonodos mediastínicos de tamaño normal. Esqueleto torácico sin lesiones.
Impresión diagnóstica: Nódulos pulmonares, de aspecto benigno (estables por más de 2 años). Leve ateromatosis cálcica aórtica.